Descripción de hallazgos: Examen técnicamente adecuado, con buena opacificación de la arteria pulmonar y sus ramas. Defecto de llene compatible con trombo en la bifurcación del tronco de la arteria pulmonar, de aspecto reciente, que se extiende de forma bilateral. A derecha compromete las arterias principal, interlobar, lobar inferior y segmentaria basal posterior; mientras que a izquierda afecta a las arterias principal, lobar inferior y el origen de las arterias segmentarias respectivas. No hay signos sugerentes de sobrecarga del ventrículo derecho. Tampoco hay evidencias de infarto pulmonar. Grandes vasos mediastínicos de calibre normal. El tronco de la arteria pulmonar mide 28 mm de diámetro. Ateromatosis aórtica, con un trombo mural en el arco, y de los vasos supraaórticos, particularmente de la arteria subclavia izquierda en su aspecto proximal, con adecuada permeabilidad hacia distal. Corazón de tamaño normal. No se observa derrame pericárdico. No se identifica derrame pleural. No se evidencia linfonodos mediastínicos aumentados de tamaño. Vía aérea principal permeable, con algunas secreciones traqueales. En el campo pulmonar derecho se aprecia un nódulo sólido perivascular en la cisura horizontal de 14 mm (imagen 156), de contorno algo espiculado. No se observa imágenes de condensación. Esqueleto torácico sin lesiones traumáticas ni destructivas. Nódulo tiroideo de 12 mm en el lóbulo izquierdo.
Impresión: Tromboembolismo agudo en el tronco de la arteria pulmonar con extensión bilateral, según lo descrito, sin sobrecarga ventricular ni infarto pulmonar. Ateromatosis aórtica, con un trombo mural en el arco, y de los vasos supraaórticos. Nódulo pulmonar sólido intracisural derecho, indeterminado. Nódulo tiroideo izquierdo.